TC de tórax

Hallazgos:
Árbol traqueo-bronquial principal permeable. Derrame pleural moderado derecho, mayor que en el estudio anterior. Atelectasia parcial de lóbulo medio. Condensación central y atelectasia de en el lóbulo inferior derecho. En el resto del parénquima no se observan imágenes de condensación, ni nódulos sospechosos. Corazón de tamaño aumentado. Prótesis valvular mitral Tronco de la arteria pulmonar de 42 mm de diámetro, la aorta ascendente mide 42 mm, resto de grandes vasos de trayecto y calibre normal. Ateromatosis calcificada de la aorta y arteria coronarias. No se observan linfonodos mediastínicos aumentados de tamaño. Reservorio de quimioterapia en región torácica superior derecha con catéter con extremo distal en vena cava superior. Alambres de esternotomía continuos. Esqueleto torácico sin lesiones infiltrativas ni traumáticas evidentes.

Impresión diagnóstica:
Derrame pleural moderado derecho. Condensación central y atelectasia en el lóbulo inferior derecho. Atelectasia parcial del lóbulo medio. Signos de hipertensión pulmonar. Dilatación de aorta ascendente y ateromatosis cálcica aorto-coronaria. Cardiomegalia.